Informe de TC de tórax
Hallazgos: Árbol tráqueo-bronquial principal permeable. Campos pulmonares sin imágenes de condensación ni nódulos. Dos imágenes quísticas pulmonares aisladas de hasta 4mm en el LSI. Pequeño nódulo pulmonar en vidrio esmerilado de 2 mm en el segmento basal lateral del LID. Grandes vasos mediastínicos de trayecto y calibre normal. No se observa linfonodos mediastínicos aumentados de tamaño. No se observa derrame pleural. Corazón de tamaño normal. Esqueleto toráxico sin alteraciones.
Impresión: Pequeño nódulo pulmonar de naturaleza indeterminada.